TC DE TÓRAX

HALLAZGOS:
Tráquea y bronquios principales permeables. Pulmones poco insuflados. Consolidación periférica en el campo pulmonar derecho, marginado por vidrio esmerilado que compromete tanto a lóbulo superior como segmento superior del lóbulo inferior, en relación a aspecto más caudal de dicho foco de condensación se reconoce un área hipodensa, tumefacta y con cavitaciones en su interior, compatible con absceso pulmonar, que contacta la pleura. Derrame pleural derecho de leve cuantía, con un espesor de 36 mm, con realce circunferencial de la pleura, consistente con empiema. Adenopatías mediastínicas paratraqueales derechas y subcarinales, y en el hilio pulmonar derecho, posiblemente reactivas. Aorta y arteria pulmonar de calibre normal, corazón de tamaño conservado. Cavidad pleural izquierda libre. No observo lesiones óseas destructivas. En la pared torácica en la región escapular derecha se reconoce un cuerpo extraño intramuscular de densidad metálica, con características de proyectil.

IMPRESIÓN:
Neumonía del campo derecho complicada con absceso pulmonar. Empiema pleural derecho. Adenopatías hiliares y mediastínicas, posiblemente reactivas.